INFORME DE TC DE TÓRAX
DESCRIPCIÓN DE HALLAZGOS: Tráquea y bronquios principales permeables. Bronquiectasias aisladas en el segmento apical del lóbulo superior derecho. Enfisema centrolobulillar confluente y paraseptal leve. Nódulos pulmonares bilaterales de distintos tamaños, hasta 25 mm, sólidos, de distribución aleatoria. Tenue foco de vidrio esmerilado en el segmento apicoposterior de lóbulo superior izquierdo, inespecífico. Leve derrame pleural bilateral, mayor a derecha. Atelectasias subsegmentarias en lóbulos inferiores. Corazón de tamaño normal. Leve derrame pericárdico. Grandes vasos mediastínicos de calibre trayecto normal. Leve ateromatosis aórtica. Catéter venoso central inserción periférica derecho con extremo en vena cava superior. No se observan linfonodos aumentado de tamaño. Lesiones osteolíticas del 9º y 11º arco costales posteriores izquierdos, ambas fracturadas, sin desplazamiento significativo de los segmentos óseos. Tiroides levemente aumentada de tamaño.
IMPRESIÓN: Nódulos pulmonares bilaterales y lesiones osteolíticas costales izquierdas, sugerentes de implantes secundarios. Leve derrame pleural bilateral y pericárdico. Enfisema pulmonar. Ateromatosis aórtica. Bocio leve.